TC DE TÓRAX

DESCRIPCIÓN DE HALLAZGOS:
Árbol traqueo-bronquial principal permeable. No se observa focos de condensación ni nódulos sospechosos. Resolución completa de la atelectasia subsegmentaria del lóbulo medio presente en examen previo. Superficies pleurales y el pericardio sin alteraciones. Corazón de tamaño normal. Ateromatosis coronaria. Grandes vasos mediastínicos de calibre conservado. Placas de ateroma calcificadas aórticas y de vasos supraaórticos. No se observan linfonodos mediastínicos mayores de 10 mm. Lesión esclerótica bien definida del séptimo arco costal izquierdo, sin reacción perióstica ni defectos de la cortical, sin cambios. En el esqueleto torácico no se observan lesiones destructivas. Pequeñas calcificaciones mamarias bilaterales, sin cambios. Reservorio de quimioterapia pectoral derecho con extremo distal del catéter en ubicación cavo atrial.

IMPRESIÓN:
Control cáncer de colon, sin signos de diseminación torácica. Resto sin cambios.